Tomografía computada de tórax

Hallazgos:
Árbol traqueo-bronquial principal permeable. Opacidades parcheadas en vidrio esmerilado en ambas bases pulmonares, con algunos nódulos centrolobulillares a derecha y densidades lineales de aspecto atelectásico. Pequeño nódulo en segmento anterior del lóbulo inferior derecho de 3 mm sin cambios. Corazón de tamaño normal. Grandes vasos mediastínicos de trayecto y calibre normales. No se observan linfonodos mediastínicos aumentados de tamaño. Esqueleto torácico sin lesiones.

Impresión:
Opacidades parcheadas en vidrio esmerilado basales bilaterales asociado a finas atelectasias, inespecíficas, hallazgos que pueden estar en el contexto infeccioso. Se sugiere controlar. Nódulo pulmonar inferior derecho, sin cambios.